Hallazgos:
El examen confirma que el contorno mediastínico inferior derecho prominente corresponde a la aurícula izquierda, que se encuentra moderadamente dilatada. Aorta torácica de calibre normal, con calcificación del arco, hay una placa no calcificada de la pared lateral derecha del segmento ascendente, de 8 mm de espesor. Arteria pulmonar de calibre normal. No observo derrame pleural ni derrame pericárdico. No hay adenopatías mediastínicas, en los hilios pulmonares, ni supraclaviculares. Nódulo de 4 mm en segmento basal anterior de lóbulo inferior derecho. Mínimo enfisema pulmonar. Incidentalmente se ve la glándula tiroides aumentada de tamaño, de densidad heterogénea.

Impresión:
Dilatación de la aurícula izquierda. Ateromatosis aórtica con placa de “alto riesgo” en la aorta ascendente. Pequeños nódulos pulmonares de aspecto indeterminado. Bocio.